TC de tórax
Hallazgos: Árbol traqueo bronquial principal permeable. Mínimo enfisema centroacinar de predominio superior. No se observa focos de condensación. Atelectasias subsegmentarias bibasales. Pequeños nódulos calcificados bilaterales, menores de 3 mm, benignos, sin cambios. Derrame pleural laminar derecho. Superficie pleural lisa. Corazón de tamaño normal. No se observa derrame pericárdico. Grandes vasos mediastínicos de calibre y trayecto normales. Placas de ateroma parcialmente calcificadas aórticas y de arterias coronarias, destacando una placa hipodensa ulcerada en el arco aórtico. No se observa linfonodos mediastínicos aumentados de tamaño. Esqueleto torácico sin lesiones traumáticas ni infiltrativas evidentes. Reservorio de QMT en región pectoral derecha, con catéter con extremo distal en vena cava superior. Enfisema de partes blandas de la pared torácica superior y cervical derecha.
Impresión: Examen sin evidencias de diseminación torácica. Mínimo enfisema pulmonar. Ateromatosis aórtica y de arterias coronarias.